TC DE TÓRAX
HALLAZGOS: Árbol tráqueo-bronquial principal permeable. Grandes vasos mediastínicos de trayecto y calibre normal. Pulmones bien insuflados, sin imágenes de condensación. Persiste disminución de volumen de segmento apical, con algunas dilataciones bronquiales y una imagen descrita anteriormente como nódulo calcificado, que ha cambiado de posición, e impresiona corresponder a un bronquiolito. Pequeños nódulos de 2mm, uno localizado en segmento anterior del lóbulo superior izquierdo, uno localizados en segmento basal anterior y basal lateral del lobulo inferior derecho, los cuales en el análisis retrospectivo ya se encontraban en examen previo, sin presentar variaciones. Dos nódulos de 2mm en el basal posterior del lobulo inferior derecho, no presentes en examen previo. No se observa derrame pleural. No se observa linfonodos mediastínicos aumentados de tamaño. Corazón de tamaño normal.
IMPRESIÓN: Pequeños nódulos de origen indeterminado, tres de ellos estables en tamaño y dos de reciente aparicion. Atelectasia segmentaria apical derecha de aspecto cicatricial, asociada a algunas bronquiectasias por tracción.